TC de tórax
Hallazgos: Vía aérea principal permeable. No se observa focos de condensación. Persisten nódulos pulmonares espiculados bilaterales, la mayoría con calcificación central, sin variaciones significativas de tamaño respecto a exámenes previos (imágenes 73, 80, 83, 126 y 195). No se observa derrame pleural ni neumotórax. Nódulo en vidrio esmerilado de 6 mm. en el segmento superior del lóbulo inferior derecho, sin cambios de tamaño. Grandes vasos mediastínicos de trayecto y calibre conservados, con algunas placas de ateromas calcificadas parietales aórticas. Corazón de tamaño conservado. Leve engrosamiento pericárdico a nivel del ápex. Linfonodos mediastínicos hiliares de tamaño normal. Engrosamiento nodular parietal del tercio medio del esófago, a nivel de la vena pulmonar superior izquierda, sin cambios. Reservorio de quimioterapia en pared torácica izquierda con catéter con extremo en vena cava superior. Mastectomía derecha.
Impresión: Nódulos pulmonares bilaterales sin variaciones significativas respecto a exámenes previos. Engrosamiento nodular parietal esofágico sin cambios.